Informe de TC de tórax
Descripción de hallazgos: Tráquea y bronquios principales permeables. Enfisema centrolobulillar y paraseptal mayor en la región de los lóbulos superiores con bulas de hasta 4,5 cm de diámetro. Enfisema descrito se agrega una enfermedad intersticial difusa caracterizada por opacidades reticulares subpleurales, bronquiectasias por tracción y panalización, alteraciones que son más destacadas en los l óbulos inferiores. Hay algunas área de aumento de densidad en vidrio esmerilado que no se encuentran relacionadas con las áreas de fibrosis visibles. En el lóbulo superior derecho se observan dos pequeños nódulos, uno en el segmento anterior de 3 mm y otro en segmento apical de 2 mm. Nódulo subpleural en la cisura menor de 4 mm y nódulo de 3 mm subpleural en el lóbulo medio. Superficies pleurales normales. Ateromatosis aórtica. Linfonodos mediastínicos de tamaño normal. Corazón sin alteraciones visibles.
Impresión: Enfisema pulmonar. Enfermedad pulmonar intersticial, difusa, con evolución a fibrosis pulmonar. Pequeños nódulos pulmonares derechos, de aspecto tomográfico indeterminado. Ateromatosis aórtica.